TC de tórax
Descripción de hallazgos: Tráquea y bronquios principales permeables, de calibre normal. Persiste de similar tamaño el nódulo sólido ubicado en el segmento anterior del LSD (imagen 91). No se identifican nuevos nódulos. Pequeño quiste aéreo en el segmento basal lateral del lóbulo inferior izquierdo, inespecífico. Sin condensación, derrame pleural ni neumotórax. No se observa linfonodos mediastínicos mayores de 10 mm. Corazón de tamaño normal. Sin derrame pericárdico. Grandes vasos mediastínicos de trayecto y calibre normal. Pequeña placa parietal calcificada en arco aórtico. Dilatación de arterias bronquiales bilaterales hasta 3 mm. Esqueleto torácico sin lesiones infiltrativas ni traumáticas evidentes. Cambios post tratamiento y reconstrucción en región mamaria izquierda.
Impresión diagnóstica: Nódulo sólido del lóbulo superior derecho, sin cambios. Dilatación de arterias bronquiales.